Hallazgos:
Examen técnicamente adecuado, con buena opacificación de la arteria pulmonar y sus ramas. No se observan defectos de llene en el árbol arterial pulmonar compatibles con trombos. Tronco de la arteria pulmonar de calibre normal, mide 27 mm de diámetro. Cámaras cardiacas de tamaño conservado, con relación VD/VI < 1. Grandes vasos mediastínicos de calibre normal. Ateromatosis aórtica, coronaria de troncos supraaórticos. Calcificación del anillo valvular mitral No se observan linfonodos mediastínicos aumentados de tamaño. Pericardio sin alteraciones. Ha aparecido derrame pleural izquierdo, de leve cuantía. Árbol traqueo-bronquial principal permeable. Persisten las bronquiectasias y bronquiolectasias por tracción centrales y periféricas, asociadas a engrosamientos pleurales, sin variaciones significativas. Ha aparecido un foco de condensación en el segmento posterior del lóbulo superior derecho, con algunas áreas en vidrio esmerilado peribroncovasculares. No se observa adenopatías mediastínicas. Algunos linfonodos hiliares calcificados. Esqueleto torácico sin lesiones destructivas ni infiltrativas evidentes.

Impresión:
Examen sin evidencias de tromboembolismo pulmonar. Foco de condensación en el lóbulo superior derecho. Derrame pleural izquierdo de leve cuantía. Enfermedad pulmonar intersticial fibrosante con patrón inconsistente con UIP, estable respecto estudio previo. Ateromatosis aortocoronaria y de troncos supraórticos. Resto del estudio sin cambios significativos.